Informe de TC de tórax
Hallazgos: Árbol traqueo-bronquial principal permeable. Masa mediastínica y conglomerado de adenopatías mediastínicas, hiliares y supraclaviculares descritas en estudios previos, de leve mayor tamaño, no significativo. Engrosamiento intersticial axial y periférico y numerosos nódulos bilaterales sin cambios significativos. Corazón de tamaño normal. Grandes vasos mediastínicos de trayecto y calibre normales. En este estudio se observa disminución significativa del derrame pleural derecho, actualmente leve. Moderado derrame pleural izquierdo, de mayor cuantía que en examen previo. Aparición de opacidades parchadas en vidrio esmerilado en la língula. Persiste foco de condensación en lóbulo superior derecho, de menor tamaño. Catéter de drenaje pleural derecho en la base del tórax. Esqueleto torácico sin lesiones traumáticas ni infiltrativas evidentes.
Impresión diagnóstica: Disminución del derrame pleural derecho, actualmente leve y aumento del derrame pleural izquierdo. Aparición de opacidades en vidrio esmerilado en la língula, posiblemente infeccioso y disminución del foco de condensación del LSD. Resto del examen sin cambios significativos.